Hallazgos:
Tráquea y bronquios principales permeables. Pulmones adecuadamente insuflados. En el parénquima pulmonar no se identifican focos de condensación ni nódulos. No se identifica derrame pleural ni pericárdico. Corazón de tamaño normal. Grandes vasos mediastínicos permeables y de calibre conservado. No se identifican linfonodos mediastínicos aumentado de tamaño. No se observan lesiones óseas traumáticas ni destructivas.

Impresión:
Examen sin hallazgos patológicos.